INFORME DE TC DE TÓRAX
HALLAZGOS: Vía aérea principal permeable. Impactaciones mucosas en la vía aérea distal. No se observa focos de condensación. Pequeño foco de vidrio esmerilado periférico en el segmento anterior del lóbulo superior izquierdo, no presente en examen previo, se han resuelto las tenues imágenes de vidrio esmerilado de la língula. Ha aparecido engrosamiento septal y fino retículo periférico bibasal. No se observa nódulos pulmonares ni derrame pleural. Grandes vasos mediastínicos permeables y de calibre normal. Corazón de tamaño conservado, leve cantidad líquido pericárdico. Estabilidad del tamaño de los linfonodos hiliares, mamarios internos y mediastínicos. Reservorio de quimioterapia pectoral derecho, con extremo de catéter en vena cava superior. Lesiones escleróticas vertebrales dorsales, sin cambios significativos. No han aparecido otras lesiones óseas. Nódulo sólido mamario derecho de 10 mm, presente en examen previo.
IMPRESIÓN DIAGNÓSTICA: Aparición de signos de enfermedad pulmonar intersticial. Pequeño foco de vidrio esmerilado del lóbulo superior izquierdo, posiblemente inflamatorio. Resto sin cambios significativos.